TC DE TÓRAX

HALLAZGOS:
Vía aérea central permeable. Pulmones poco insuflados, presentando extensas opacidades en vidrio esmerilado y de relleno alveolar de distribución preferente periférica y mayor compromiso de lóbulos inferiores. No hay derrame pleural ni pericárdico. Adenopatía subcarinal de 10 mm. Corazón y vasos mediastínicos de calibre y configuración normales. No observo neumotórax ni neumomediastino.

IMPRESIÓN:
Extensa neumonía multifocal en patrón típico de COVID 19.